INFORME DE TC DE TÓRAX
DESCRIPCIÓN DE HALLAZGOS: Vía aérea principal permeable. Engrosamiento difuso de las paredes bronquiales leve. Impactaciones mucosas de la vía aérea distal del lóbulo inferior derecho. No se observa focos de condensación. Persisten focos de condensación periféricos y engrosamiento pleuropulmonar en lóbulos superiores, asociado a bronquiectasias quísticas y cilíndricas y algunas opacidades en vidrio esmerilado peribroncovasculares también en los lóbulos superiores, estables en cuanto a su extensión. Escasos nodulillos centrolobulillares periféricos en el lóbulo inferior derecho o menores en estudio previo. Opacidades reticulares y bronquiectasias por tracción aisladas en la periferia del lóbulo inferior derecho. Tenue patrón de atenuación en mosaico pulmonar bilateral, más acentuado los lóbulos inferiores, con disminución de los vasos en las zonas de menor densidad, que se acentúa en espiración. No se observa nódulos pulmonares sospechosos ni derrame pleural. Grandes vasos mediastínicos permeables y de calibre normal. Corazón de tamaño normal, sin derrame pericárdico. No se observa adenopatías mediastínicas. Esqueleto torácico sin lesiones infiltrativas. Pequeña fractura del ángulo anterosuperior izquierdo del cuerpo vertebral de T12.
IMPRESIÓN: Hallazgos compatibles con fibroelastosis pleuropulmonar, estable en extensión. Signos de bronquiolitis constrictiva.